Tomografía computada de tórax
Hallazgos: Cambios postquirúrgicos de interposición enteral mediastínica anterior retroesternal y faringo-entero anastomosis en región cervical lateral izquierda. Control de la colección cervicotorácica posterolateral izquierda a la tráquea ya conocida, la cual a pesar de haber disminuido de tamaño, impresiona comunicada al espacio pleural derecho, agregando en este control moderado hidroneumotórax con componente líquido y burbujas aéreas con signos de loculación. Se aprecian bolsillos hacia el aspecto basal posterior y medial del hemitórax derecho e intra cisural. Corchetes metálicos desplazados a la cavidad pleural derecha. Tubo de drenaje en espacio pleural, posicionado hacia el tercio superior y lateral del campo pulmonar, en relación a derrame. Derrame pleural izquierdo, de significativa menor cuantía, actualmente laminar. Atelectasias casi completa del lóbulo inferior derecho y parcial del lóbulo medio. Opacidades en vidrio esmerilado en el segmento posterior del lóbulo superior derecho y engrosamiento de los septos en campo pulmonar derecho, mayor hacia el lóbulo medio e inferior, que impresionan en contexto inflamatorio infeccioso. Tráquea y bronquios principales permeables. Grandes vasos mediastínicos de calibre conservado. Corazón de tamaño normal. No se observa derrame pericárdico. Han aparecido adenopatías paratraqueales derechas y subcarinales, la mayor de ellas de 16 mm. También se han agregado adenopatías hiliares derechas de hasta 15 mm.
Impresión: Colección mediastínica retrotraqueal, con hallazgos sugerentes de extensión hacia la cavidad pleural derecha. Se ha agregado hidroneumotórax, con signos de loculación. Adenopatías mediastínicas e hiliares derechas, de aspecto reactivo. Derrame pleural izquierdo, de menor cuantía. Resto del estudio sin cambios significativos que consignar.